Descripción de hallazgos:
Pulmones adecuadamente insuflados. Árbol traqueo-bronquial principal permeable. Patrón de atenuación en mosaico asociado a engrosamiento bronquial como signos de enfermedad de vía aérea. Discreto engrosamiento de septos interlobulillares apicales, inespecífico. Áreas de leve enfisema centrolobullillar de predominio en lóbulos superiores. No se observa focos de condensación ni nódulos sospechosos. No se observa engrosamiento ni derrame pleural. Tampoco hay neumotórax. Corazón de tamaño normal. No se observa engrosamiento ni derrame pericárdico. Grandes vasos mediastínicos de trayecto y calibre conservado. Ateromatosis calcificada aórtica, coronaria y en troncos supraaórticos. Calcificaciones en el plano valvular aórtico. No se observan adenopatías hiliares ni mediastínicas. Colelitiasis. Esteatosis hepática difusa. Esqueleto torácico sin lesiones traumáticas ni infiltrativas evidentes.

Impresión:
Signos de enfermedad de vía aérea. Leve enfisema centrolobulillar. Ateromatosis calcificada aortocoronaria y en troncos supraaórticos. Calcificaciones valvulares aorticas. Colelitiasis. Esteatosis hepática.